Informe de TC de tórax
Hallazgos: Tráquea y bronquios permeables, de calibre conservado. Extensas áreas de aumento de atenuación en vidrio esmerilado en el parénquima pulmonar, que predominan en regiones medias y superiores, con focos de relleno alveolar en el segmento superior del lóbulo inferior izquierdo y bandas parenquimatosas basales bilaterales. Nódulo periférico en el lóbulo inferior derecho de 6 mm. Derrame pleural laminar bilateral. Grandes vasos mediastínicos de trayecto y calibre conservado. Corazón de tamaño normal. Pericardio sin alteraciones. Linfonodos hiliares y mediastínicos de tamaño normal.
Impresión diagnóstica: Extenso compromiso en vidrio esmerilado y condensación en el lóbulo inferior izquierdo, concordante con la sospecha de P. jiroveci. Pequeño nódulo pulmonar derecho de naturaleza indeterminada.